Tomografía computada de tórax

Hallazgos:
Tráquea y bronquios principales permeables, de calibre normal, sin lesiones luminales. Parénquima pulmonar de volumen y arquitectura conservados, no se demostró masas, nódulos ni ocupación del espacio aéreo. En el mediastino no se observa adenopatías, corazón de tamaño normal, presentando calcificación tras mural, severa de aspecto inferolateral del anillo mitral, con características de degeneración caseosa. Calcificación moderada de la aorta torácica y arterias coronarias, inclusive el tronco izquierdo.

Impresión:
Degeneración caseosa del anillo valvular mitral. Ateromatosis aortocoronaria.